TC de tórax

Hallazgos:
Pulmones adecuadamente insuflados. Tráquea y bronquios principales permeables, de calibre y trayecto conservado. Grandes vasos mediastínicos de calibre y trayecto conservado. La aorta ascendente mide 35 mm, la aorta descendente mide 21 mm. El tronco de la arteria pulmonar mide 23 mm . No se observan adenopatías mediastínicas. El corazón es de tamaño normal. No se observa derrame pericárdico. En el segmento apical y anterior del lóbulo superior derecho se observa una banda lineal en el eje anteroposterior, de aspecto cicatricial, asociado a algunas bronquiectasias centrales. En el segmento lateral del lobulo medio se observa un nódulo poligonal paracisural de 4 mm. Calcificación de 5,4 mm en el espesor de la mama derecha. No se observa derrame pleural ni neumotórax. El examen en ventana ósea no evidencia lesiones líticas ni blásticas. Masa sólida exofítica en el polo superior del riñón derecho que mide 5.8 cm de diámetro.

Impresión diagnóstica:
Cambios de aspecto post actínico en lóbulo superior derecho. Nodulo poligonal paracisural en lobulo medio, de aspecto benigno, compatible con linfonodo intrapulmonar, Masa sólida renal derecha.